TC de tórax

Hallazgos:
Examen técnicamente adecuado, con buena opacificación de la arteria pulmonar y sus ramas. No se observan defectos de llene en el árbol arterial pulmonar . Tronco de la arteria pulmonar de calibre normal (27 mm). Cámaras cardiacas de tamaño conservado, con relación VD/VI < 1. Grandes vasos mediastínicos sin alteraciones. Placas ateromatosas calcificadas en el arco aórtico y troncos supraaórticos. Persisten los linfonodos mediastínicos aumentados de tamaño. Leve derrame pleural derecho. No se observa derrame pericardico. Árbol traqueo-bronquial principal permeable. Focos de condensacion perifericos en ambos lobulos inferiores, posiblemente por fenómenos atelectásicos. Esqueleto torácico sin lesiones traumáticas. Persisten las masas paravertebrales bilaterales, sin cambios significativos respecto a estudios previos.

Impresión diagnóstica:
Examen sin evidencias de tromboembolía pulmonar. Leve derrame pleural derecho. Masas paravertebrales y adenopatías mediastínicas sin cambios significativos.